Tomografía computada de tórax
Descripción de hallazgos: Se obtuvo adecuada representación del territorio arterial pulmonar con inyección de contraste endovenoso, demostrando tronco de la arteria pulmonar de calibre normal. Defecto neto en la rama basal posterior del lóbulo inferior derecho, compatible con tromboembolismo. No hay opacidades pulmonares sugerentes de infarto. La traquea y bronquios principales permeables, con engrosamiento difuso de las paredes bronquiales y algunas bronquiectasias cilíndricas en lóbulo medio y língula. Extensa alteración del parénquima pulmonar caracterizado por opacidades centro-lobulillares en árbol en brote que se distribuyen en ambos campos en forma simétrica y que ya estaban presentes en estudio previo del año 2009 aunque en menor extensión. Se asocia a signos de atrapamiento aéreo parchado. Aorta torácica de calibre normal. No observo adenopatías mediastínicas. No hay derrame pleural ni pericárdico. Corazón de tamaño normal, sin alteración de cavidades derechas.
Impresión diagnóstica: Tromboembolismo pulmonar sin signos de sobrecarga de cavidades derechas. Extensa alteración de la vía aérea con patrón predominante de bronquiolitis exudativa.